TC de tórax

Hallazgos:
Árbol tráqueo-bronquial principal permeable. Grandes vasos mediastínicos de trayecto y calibre normal. Nódulo pulmonar de 24 mm en segmento posterior del LID, sin variaciones significativas. Nódulo pulmonar de 26 mm en segmento anterior del LII, sin variaciones significativas, Los restantes nódulos pulmonares también permanecen estables en tamaño. Patrón reticular y en vidrio esmerilado, de predominio periférico, sin variaciones. En el tercio superior del hemitórax izquierdo se ha hecho evidentes tres engrosamientos pleurales nodulares, el mayor de 8 mm de diámetro, que han aumentado de tamaño (dos de ellos casi imperceptibles en examen previo). Adenopatías paratraqueales izquierdas, paraaorticas e hiliares, sin cambios significativos.. No se observa neumotórax Corazón de tamaño normal.

Impresión:
Implantes secundarios pulmonares, sin variaciones significativas. Aumento de tamaño de nódulos pleurales a izquierda